DESCRIPCIÓN DE HALLAZGOS: Árbol traqueo-bronquial principal permeable. Derrame pleural bilateral leve, mayor a izquierda. Enfisema paraseptal leve de predominio periférico y en segmentos superiores. Opacidades en vidrio esmerilado en segmentos anteriores de ambos lóbulos superiores, mayor a derecha, posiblemente hipo ventilatorias. opacidad reticulares y formaciones quísticas subpleurales de predominio periférico basal. Superficies pleurales y pericardio sin alteraciones. Aumento tamaño cardíaco a expensas de aumento de tamaño de cavidades izquierdas. Stents proyectados en arteria DA y circunfleja. Grandes vasos mediastínicos de trayecto y calibre conservados. Placas de ateromas en el arco aórtico no calcificadas, leve dilatación del arco distal. Dilatación de la vena cava inferior y las venas hepáticas. No se observa linfonodos mediastínicos comentada de tamaños. Esqueleto torácico sin lesiones traumáticas infiltrativas evidentes.
IMPRESIÓN: Derrame pleural bilateral , mayor a izquierda. Enfisema paraseptal leve asociado a signos de bronquiolitis respiratoria con fibrosis. Signos de edema pulmonar intersticial. Cardiomegalia, enfermedad coronaria tratada con angioplastia. Ateromatosis aortocoronaria.